Hallazgos: Examen técnicamente adecuado, con buena opacificación de la arteria pulmonar y sus ramas. Nuevamente se identifican los defectos de llene centrales compatibles con trombo, en las ramas para los segmentos basal anterior, posterior y basal lateral del lóbulo inferior derecho. Ya no se identifican los defectos de llene en la rama para los segmentos apical, anterior y posterior del lóbulo superior derecho ni el de las ramas subsegmentarias en el segmento anterior de lóbulo superior izquierdo. Tronco de la arteria pulmonar de menor calibre que en estudio previo, actualmente mide 26 mm de diámetro. Cámaras cardiacas de tamaño conservado, con relación VD/VI < 1. Grandes vasos mediastínicos sin alteraciones. No se observan linfonodos mediastínicos aumentados de tamaño. Leve derrame pleural derecho con densidad líquida y sin signos de loculación, de menor cuantía en estudio previo. No se identifica derrame pleural izquierda. Pericardio sin alteraciones. Árbol traqueo-bronquial principal permeable. No se identifican imágenes de condensación ni nódulos mayores de 6 mm. Atelectasia subsegmentaria pasiva basal derecha de menor cuantía. Banda atelectásica anteromedial izquierda Esqueleto torácico sin lesiones destructivas. espondilosis dorsal.
Impresión diagnóstica: Trombo embolismo pulmonar agudo multisegmentario derecho conocido, sin signos actuales de sobrecarga cardíaca derecha. Leve derrame pleural derecho asociado a atelectasia subsegmentaria pasiva, de menor cuantía. NOTA: se avisa resultado crítico a médico del Servicio de urgencia Dr. [NOMBRE] 14:55.